Tomografía computada de tórax

Hallazgos:
Árbol tráqueo-bronquial principal permeable. Atelectasias parciales bilaterales de los lóbulos inferiores y bandas atelectásicas bilaterales. Persisten los dos nódulos sólidos en el segmento lateral del lóbulo medio de 6 y 4 mm. Severo derrame pleural izquierdo con componente cisural y signos de loculación, asociado a atelectasia del LII, ingula y parte del LSI. Ya no se observa derrame pleural a derecha. Corazón de tamaño normal. Moderado derrame pericárdico asociado a engrosamiento y aumento de captación del pericardio. Grandes vasos mediastínicos de calibre y trayecto normales. Aumento en número de linfonodos paratraqueales derechos superior e inferior y subcarinales de hasta 8 mm. No se observan lesiones óseas destructivas.

Impresión:
Severo derrame pleural izquierdo con algunos signos de loculación, asociado a atelectasia completa del LII y parcial del LSI. Moderado derrame pericárdico, con signos sugerentes de pericarditis. Nódulos pulmonares derecho de naturaleza indeterminada.